Informe de TC de tórax

Descripción de hallazgos:
Vía aérea principal permeable. No se observa focos de condensación. Muy pequeño nódulo de 2 mm en el segmento apical del lóbulo superior derecho, sin cambios. No han aparecido otros nódulos. Superficie pleural lisa, sin derrame. Grandes vasos mediastínicos permeables y calibre normal. Corazón de tamaño normal, sin derrame pericárdico. No se observa adenopatías. En particular, se ha resuelto la dilatación del conducto torácico y no son evidentes adenopatías retrocrurales en este control. Clips metálicos en mediastino posterior. No se identifica lesiones óseas destructivas o traumáticas.